INFORME DE TC DE TÓRAX
HALLAZGOS: Tráquea y bronquios principales permeables, algunas secreciones en la vía aérea principal no obstructivas. Engrosamiento bronquial bilateral. Bronquiectasias cilíndricas en el segmento apical del lóbulo superior derecho. Escasas imágenes de en el enfisema una bula apical derecha de 13 mm. No se observan focos de condensación o nódulos mayores de 5 mm. Se observa derrame pleural. Aorta torácica y arteria pulmonar de calibre conservado. Corazón de tamaño normal. No se observan adenopatías hiliares o mediastínicas. Linfonodos cervicales inferiores y axilares normales. Estructura ósea sin lesiones destructivas o infiltrativas.
IMPRESIÓN DIAGNÓSTICA: Escasas bronquiectasias apicales derechas. Mínimos enfisema pulmonar.